Descripción de hallazgos:
Tráquea y bronquios principales permeables. Leve engrosamiento de las paredes bronquiales. Condensación en el segmento anterior del LSI de 42 por 16 mm. con broncograma aéreo, que genera retracción de la pleura visceral y de los bronquios adyacentes. Ha disminuido de tamaño y ha desaparecido la imagen de cavitación que se observaba en su interior. Opacidad focal en vidrio esmerilado de 7 por 21 mm en lóbulo medio (imagen 67) y lóbulo superior derecho (imagen 34), ambos de menor tamaño. Nódulo mixto de 9 mm en el segmento basal posterior del LII, de menor tamaño. Corazón de tamaño normal. Pericardio sin alteraciones. Grandes vasos mediastínicos de calibre normal. Como variante anatómica se observa una arteria subclavia derecha aberrante. No se observan linfonodos mediastínicos aumentados de tamaño. Nódulo quistico tiroideo, ístmico, de 13 por 12 mm No se observan lesiones óseas destructivas.

Impresión:
Remisión parcial del foco de condensación cavitado del LSI. La evolución es compatible con un absceso pulmonar. Nódulo mixto en el lobulo inferior izquierdo que se sugiere controlar. Nódulo tiroideo.